Hallazgos:
Vía aérea principal permeable. Diminución de tamaño de la mayoría de los nódulos pulmonares, con cavitación de algunos de estos. Como ejemplo, un nódulo del segmento superior del LID mide 7 mm, antes 9 mm (imagen 176); otro del segmento basal medial del mismo lóbulo mide 8 mm, antes 9 mm (imagen 187) y un nódulo de la língula que actualmente mide 4 mm, antes medía 7 mm (imagen 196). No se identifica la aparición de nuevos nódulos. Corazón con leve dilatación aneurismática apical del VI, de aspecto secuelar, sin cambios. Stent en arteria DA. Superficies pleurales y pericardio sin alteraciones. Grandes vasos mediastínicos permeables. Mínimas placas ateromatosas aórticas calcificadas. No se identifican adenopatías. No se observan lesiones óseas de carácter destructivo. Leve acuñamiento anterior del cuerpo vertebral T12, de similares características. Reservorio de quimioterapia subcutáneo pectoral derecho, con extremo distal de su catéter en vena cava superior.

Impresión:
Diminución de tamaño de los nódulos pulmonares bilaterales. Resto del estudio sin cambios significativos.